TC de tórax

Hallazgos:
Árbol tráqueo bronquial principal permeable. No observo focos de condensación ni nódulos pulmonares. En el segmento lateral del lóbulo medio (imagen 212) se observa una opacidad ovalada que impresiona corresponder a un foco de impactación mucosa. No observo derrame pleural. Corazón de tamaño normal. Pericardio sin alteraciones. Grandes vasos mediastínicos de calibre y trayecto conservados. No observo linfonodos mediastínicos aumentados de tamaño. Esqueleto torácico sin lesiones traumáticas ni infiltrativas evidentes.

Impresión:
Examen sin hallazgos de significado patológico.